Informe de TC de tórax

Descripción de hallazgos:
Importante atelectasia pulmonar izquierda completa en el lóbulo inferior y parcial en el lóbulo superior izquierdo con gruesas calcificaciones, de aspecto crónico.. Disminución de calibre del bronquio principal izquierdo asociado a la presencia de bronquiectasias cilíndricas y varicosas izquierdas con impactaciones mucosas en bronquios subsegmentarios del mismo lóbulo. Leve a moderado engrosamiento bronquial. Desviación del mediastino a izquierda de hiperinsuflación compensatoria del pulmón derecho. Numerosos granulomas calcificados derechos y banda cicatriciales en el segmento superior del lóbulo inferior. Leve disminución de la atenuación pulmonar en el segmento anterior del lóbulo superior derecho. Nódulo en vidrio esmerilado de 5 mm en el segmento posterior del lóbulo superior derecho (imagen 63) Área de vidrio esmerilado del lóbulo inferior izquierdo, inespecífica. No se observan imágenes categóricas de de árbol en brote. No se observa derrame pleural. Corazón de tamaño normal. Leve cantidad de líquido pericárdico. Grandes vasos mediastínicos de calibre normal y desplazados hacia la izquierda. Dilatación de arterias bronquiales izquierdas. Arterias bronquiales ectópicas. No se observan linfonodos mediastínicos mayores de 10 mm. Esqueleto torácico sin lesiones traumáticas ni infiltrativas evidentes.

Impresión diagnóstica:
Severa atelectasia cicatricial pulmonar izquierda. Bronquiectasias izquierdas con cambios inflamatorios. Numerosos granulomas calcificados bilaterales. Pequeña opacidad nodular superior derecho inespecífica.